Tomografía computada de tórax
Hallazgos: Árbol traqueo-bronquial principal permeable. Parénquima pulmonar sin imágenes de condensación ni nódulos mayores a 3 mm. No se observan linfonodos mediastínicos aumentados de tamaño. Corazón de tamaño normal. Pericardio sin alteraciones. Grandes vasos mediastínicos de trayecto y calibre normales. Ateromatosis de aorta y sus ramas coronarias. No se observa derrame pleural. Cambios degenerativos de columna dorsal. Nódulo tiroideo izquierdo sin cambios respecto a examen previo.
Impresión: Examen sin evidencias de diseminación torácica de primario conocido. Ateromatosis aortocoronaria. Nódulo tiroideo izquierdo, sin cambios.